Informe de TC de tórax

Descripción de hallazgos:
Artefacto de movimiento. Vía aérea principal permeable. Asimetría de volumen de los campos pulmonares, con menor volumen del pulmón izquierdo. Engrosamiento septal focal del lóbulo inferior izquierdo, asociado a tenues opacidades nodulares mal definidas. Atelectasias subsegmentarias del lóbulo superior izquierdo. Focos de condensación del lóbulo inferior izquierdo, con un pequeño foco hipodenso y de patrón heterogéneo en la periferia del segmento basal anteromedial del lóbulo inferior izquierdo. Leve derrame pleural izquierdo. No se observa neumotórax. Grandes vasos mediastínicos de calibre conservado, con extensas placas de ateroma calcificadas parietales aórticas y de troncos supraaórticos. Arteria pulmonar y sus ramas permeables. Corazón aumentado de tamaño, principalmente a expensas de las cavidades izquierdas. Calcificaciones en el plano valvular mitral y aórtico y extensas calcificaciones en arterias coronarias. Signos de cirugía de revascularización miocárdica. Engrosamiento parietal concéntrico del esófago proximal. Linfonodo paratraqueal superior derecho de 10 mm. Linfonodos cervicales inferiores bilaterales de hasta 11 mm. Alambres de cerclaje de esternotomía continuos.

Impresión:
Engrosamiento parietal del esófago proximal de aspecto neoplásico. Adenopatías paratraqueal superior derecha y cervicales inferiores. Focos de condensación del lóbulo inferior izquierdo. Por el aspecto heterogéneo del foco de menor tamaño, no es posible descartar que corresponda a un infarto. Leve derrame pleural izquierdo. Engrosamiento septal asimetrico en LII que puede corresponder a edema si bien no se puede descartar linfangitis carcinomatosa. Cardiomegalia, con crecimiento de cavidades izquierdas, cardiopatia coronaria operada. Extensa ateromatosis cálcica de aorta, troncos supraaórticos y arterias coronarias.